Informe de TC de tórax
Hallazgos: Árbol traqueo-bronquial principal permeable. Atelectasia de segmentos basales de lóbulo inferior izquierdo, con un área hipovascular en el segmento basal posterior, de centro heterogéneo predominantemente hipodenso, asociada a leve derrame pleural ipsilateral. Atelectasia - condensación en la língula. Incontables nódulos y masas pulmonares bilaterales, distribuidos al azar, algunos nódulos han aumentado en tamaño, a modo de ejemplo un nódulo del segmento basal posterior del lóbulo inferior derecho, mide 24 mm (medía 20, imagen 223), otros se han confluido formando masas con escaso realce. Los nódulos derechos de mayor tamaño del lóbulo superior presentan halo en vidrio esmerilado, posiblemente hemorrágico. No se observa derrame pericárdico. Corazón de tamaño normal. Grandes vasos mediastínicos de trayecto y calibre normal. Ateromatosis aórtica y coronaria. Adenopatías subcarinal de 15 mm, no presente en examen previo. Ha disminuido de tamaño la adenopatía paratraqueal inferior derecha y ha aumentado una retrotraqueal, mide 9 mm. No se observa lesiones óseas destructivas. Secuelas de fracturas de 6°, 7°, 8° y 9° costillas derechas. Espondilosis dorsal. Granuloma calcificado hepático. Clips quirúrgicos de colecistectomía. De línea engrosamiento de las glándulas suprarrenales.
Impresión: Atelectasia del lóbulo inferior izquierdo, con foco hipovascular en el segmento basal posterior, que puede corresponder a infarto o a neumonía abscedada. Múltiples nódulos y masas pulmonares compatibles con implantes secundarios, con signos de progresión. Aparición de adenopatía subcarinal. Leve derrame pleural izquierdo. Ateromatosis aortocoronaria.